TC de tórax

Hallazgos:
Control de neumonia. VIH: Ha disminuido el compromiso pulmonar bilateral y no se han agregado otras opacidades pulmonares. Mejor insuflación pulmonar. Ha disminuido el derrame pleural bilateral. No se observan signos de loculación. Engrosamiento leve de paredes bronquiales y de septos en la base derecha sin variaciones. Ventrículo izquierdo aumentado de tamaño. Leve derrame pericárdico sin variaciones. No se observan adenopatías mediastínicas. Discopatía dorsal degenerativa.